Tomografía computada de tórax

Descripción de hallazgos:
Árbol traqueo-bronquial principal permeable. No se observa imágenes de condensación ni nódulos mayores de 5 mm. Superficies pleurales y pericardio sin alteraciones. Corazón de tamaño normal. Grandes vasos mediastínicos de trayecto y calibre normales. No se observan linfonodos mediastínicos mayores de 10 mm. Disminución de la altura del muro anterior de la 11° vertebra dorsal, sin desplazamiento del muro posterior, compatible con fractura por acuñamiento, junto a espondilosis dorsal, sin cambios significativos en comparación con examen previo. Resto del esqueleto torácico sin lesiones óseas traumáticas ni destructivas. En el tejido adiposo extrapleural de los espacios intercostales posteriores séptimo, octavo y noveno a izquierda y 6ª y 8º a derecha se observa pequeños nódulos con densidad partes blandas hipovasculares, de contornos lobulados, bien definidos, el mayor de aproximadamente 30 mm, que impresionan relacionados con el paquete vasculonervioso subcostal y que no ha variado respecto a examen previo.

Impresión diagnóstica:
Examen sin evidencias de diseminación en tórax. Acuñamiento de la 11° vértebra dorsal. Nódulos de partes blandas intercostales bilaterales, posiblemente de origen neural, sin cambios significativos.